Tomografía computada de tórax
Hallazgos: Tráquea aumentada de calibre lateralizada a derecha secundario a atelectasia cicatricial en el lóbulo superior derecho. Bandas lineales pleuro parenquimatosa fibro retráctiles en ambos lóbulos superiores. Determina bronquiectasias y bronquiolectasias cilíndricas por tracción, mas acentuadas en el ápice derecho, donde condicionan disminución del volumen pulmonar. Patrón de atenuación en mosaico pulmonar bilateral, de predominio apical derecho. Algunos tapones mucosos bilaterales. Atelectasia subsegmentaria del lóbulo superior izquierdo. No hay evidencias de derrame pleural. Focos de condensación en el LSD LID yLII. No se observa linfonodos mediastínicos aumentado de tamaño. Tronco de la arteria pulmonar mide 35 mm. No se observan defectos de llene en las arterias pulmonares sugerentes de trombos. Ateromatosis cálcica aortocoronaria Acentuada cifosis dorsal. Esqueleto torácico sin lesiones infiltrativas.
Impresión: Disminución de volumen pulmonar, bandas pleuroparenquimatosas fibroretractiles apicales y atelectasias cicatriciales en ambos lóbulos superiores en contexto de secuelas de TBC Signos de enfermedad la vía aérea pequeña. Focos de condensacion multilobar Dilatación del tronco arteria pulmonar. Ateromatosis aortocoronaria.